Descripción de hallazgos:
Se inyecta medio de contraste a través de via venosa subclavia. El extremo distal de esta via venosa se encuentra en posición anómala ya que el medio de contraste se deposita en su totalidad en mediastino, sin observase contrate en vena cava superior o tronco venoso braquiocefalico. Tráquea proximal desplazada a derecha, con leve disminución de su calibre secundario a un nódulo tiroideo izquierdo. Bronquios principales de calibre normal. Corazón de tamaño normal. Aorta y vasos supraaórticos de calibre conservado. Condensación y atelectasia global del lobulo inferior derecho y parcial del inferior izquierdo. Moderado derrame pleural bilateral, mayor a derecha, con leve cantidad de contraste este ultimo. Tubo de drenaje pleural intercostal derecho ubicado en el plano de la cisura y con su extremo distal en el parénquima pulmonar. Leve cantidad de derrame pericárdico. Leve neumotórax derecho. Escaso enfisema subcutáneo en relación a la inserción del tubo pleural.

Impresión:
Via venosa en posición anómala con extravasación de medio de contraste a mediastino y cavidad pleural. Escaso neumotórax derecho. Drenaje pleural derecho intracisural y con extremo distal posiblemente intraparenquimatoso Nódulo tiroideo izquierdo que se sugiere estudiar en forma dirigida con ecografía.